TC de tórax

Hallazgos:
Nódulo espiculado del segmento anterior del lóbulo superior derecho que contacta la superficie pleural mediastínica, ha aumentado de tamaño, actualmente mide 25 mm (examen anterior: 18 mm). El resto de los numerosos nódulos pulmonares bilaterales no han variado significativamente. Enfisema pulmonar centrolobulillar-paraseptal y densidades lineales con distorsión de la arquitectura de aspecto cicatricial sin cambios significativos. Adenopatías hiliares bilaterales, de similares características que estudio anterior. No se observan linfonodos mediastínicos aumentados de tamaño. Leve ectasia de aorta ascedente. Ateromatosis calcica cayado aortico y aorta descendente. Arteria pulmonar de calibre normal. No se observa derrame pleural ni neumotórax. Cámaras cardíacas de tamaño normal.

Impresión:
Nódulo pulmonar espiculado del LSD con aspecto de neoplasia broncogénica, de mayor tamaño que estudio previo. Múltiples nódulos pulmonares bilaterales, sin variación significativa respecto a estudio anterior. Residuales? Silicosis? Enfisema pulmonar estable. Adenopatías hiliares bilaterales. Ateromatosis aortica.